INFORME DE TC DE TÓRAX

HALLAZGOS:
Árbol traqueobronquial principal permeable, con paredes bronquiales con calcificaciones. Bronquiectasias varicosas en segmento basal medial del lóbulo inferior derecho. Múltiples nódulos sólidos de tamaño variable hasta 2,8 cm, de bordes bien delimitados, algunos de ellos polilobulados, que siguen distribución aleatoria. Patrón de atenuación en mosaico con menor calibre de los vasos en las zonas de parénquima con menor densidad. Además se observa opacidades reticulares subpleurales bilaterales simétricas, con algunas bronquielectasias por tracción, sin panal. No se observan focos de condensación ni derrame pleural. Adenopatías mediastínicas e hiliares bilaterales, que comprometen múltiples grupos ganglionares, la mayor de ellas de 32 mm en el grupo paratraqueal inferior derecho, que comprime la vena cava superior. Corazón de tamaño normal. Ateromatosis coronaria calcificada difusa. No se observa derrame pericárdico. Placas de ateroma calcificadas y no calcificadas en aorta y vasos supraórticos. Arteria pulmonar mide 23mm. No se observa lesiones de carácter destructivo en esqueleto torácico. Engrosamiento sinovial con calcificaciones en ambas articulaciones glenohumerales. En cortes de abdomen se observa múltiples lesiones focales hipodensas. Lesión renal cortical izquierda de aspecto quístico, nefrolitaisis izquierda de 7 mm, sin hidronefrosis.

IMPRESIÓN DIAGNÓSTICA:
Múltiples nódulos pulmonares que por su morfología y distribución son sugerentes de metástasis de origen hematógeno. Adenopatías mediastínicas e hiliares bilaterales. Bronquiectasias en lóbulo inferior derecho. Signos de fibrosis pulmonar con patrón de probable UIP. Ateromatosis aortocoronaria y de vasos supraórticos. Lesiones focales hepáticas sugerentes de implantes secundarios.